Hallazgos:
En el pulmón derecho no se observan focos de condensación. Los pequeños nódulos pulmonares no presentan variaciones. La masa mediastínica-hiliar izquierda ha aumentado significativamente de tamaño, antes media 4.6 cm de diámetro mayor y actualmente mide 11 x 9.3 cm. Persisten los signos de invasión de la arteria pulmonar y el engrosamiento de paredes bronquiales en la regiones centrales del pulmón izquierdo y actualmente la masa rodea casi completamente arteria subclavia izquierda. También ha aumentado significativamente de tamaño la adenopatía mediastinica visible que mide 5 cm. El pulmón adyacente se observa atelectásico. Con uso de contraste endovenoso se evidencia que la masa descrita se irriga a través de arteria bronquial izquierda y existen varias colaterales vasculares en la región anterior, algunas de ellas dependientes de la mamaria que se relacionan con la masa descrita. El pulmón propiamente tal no presenta focos de condensación. Opacidades lineales de aspectro residual. Leve derrame pleural izquierdo, sin variaciones significativas. Corazón sin variaciones.

Impresión:
Ca pulmonar en etapa IV. Aumento significativo de tamaño de la masa hiliar y mediastínica izquierda y la adenopatía descrita en examen previo.